Hallazgos: Se obtiene adecuada representación de la arteria pulmonar hasta ramas segmentarias no evidenciando defectos de llene sugerentes de trombo-embolismo. La arteria pulmonar se encuentra levemente dilatada alcanzando los 33 mm Similar cuantía del derrame pleural loculado, aun con burbujas de gas en zonas dependientes y no dependientes. Los tubos de drenaje pleural se encuentran en similar posición, ambos en contacto con el derrame. Derrame pleural derecho de leve cuantía de similar magnitud que en estudio previo. Han aumentado los focos de aumento de la densidad en vidrio esmerilado que actualmente comprometen gran parte del lóbulo superior derecho, lóbulo medio y segmentos posteriores del lóbulo inferior derecho. No se asocia a engrosamiento del intersticio peribroncovascular. Múltiples linfonodos mediastínicos levemente aumentados de tamaño. Persiste el derrame pericárdico. Cavidades cardíacas de tamaño en límites normales.
Impresión: Examen sin signos de tromboembolismo pulmonar. Derrame pleural izquierdo de aspecto loculado, probablemente empiema. Aumento de las opacidades en vidrio esmerilado del pulmón derecho sugerente de edema pulmonar no cardiogénico (SDRA).